Tomografía computada de tórax

Hallazgos:
Árbol tráqueo-bronquial principal permeable. Grandes vasos mediastínicos de trayecto y calibre normal. Nódulo periférico de 2 mm en el segmento anterior del LSD. Nódulo periférico de 4 mm en el segmento lateral del lobulo medio. Dos Nódulos periféricos de 3 mm en el segmento basal anteromedial del LII. Nódulo periférico de 2 mm en el segmento lingular inferior. No se observa derrame pleural. Linfonodos mediastínicos aumentados en numero. Corazón de tamaño normal.

Impresión diagnóstica:
Pequeños nódulos de naturaleza indeterminada.